Tomografía computada de tórax
Hallazgos: Tráquea y bronquios principales permeables. Enfisema pulmonar moderado de predominio centro lobulillar en lóbulos superiores. Nódulo pulmonar de 4 mm en segmento medial de lóbulo medio. Banda atelectásica para aórtica. La aorta torácica se ve elongada tortuosa, y con áreas de dilatación de su segmento descendente, alcanzando un diámetro máximo aproximado de 5 cm a nivel de la aurícula izquierda, también tiene un aneurisma sacular anterior en su tercio medio. No hay derrame pleural ni pericárdico. Calcificaciones de la aorta ascendente de las arterias coronarias. Corazón de tamaño normal. El esófago torácico se ve dilatado y presenta nivel hidroaéreo.
Impresión: Moderado enfisema pulmonar. Nódulo pulmonar del lóbulo medio. Dilatación de la aorta descendente en el contexto de disección ya conocida. Dilatación del esófago torácico con nivel hidroaéreo.